Tomografía computada de tórax
Hallazgos: Árbol traqueo-bronquial principal permeable. Extenso compromiso pulmonar bilateral tanto periférico como peribroncovascular, caracterizado por vidrio esmerilado y condensación, el vidrio esmerilado predomina en regiones anteriores y superiores y las condensaciones hacia posterior y en las bases. No se identifican nódulos sospechosos. Superficies pleurales y pericardio sin alteraciones. Corazón de tamaño normal. Grandes vasos mediastínicos de trayecto y calibre normales. Adenopatía paratraqueal superior izquierda de 12 mm. Esqueleto torácico sin lesiones de aspecto agresivo.
Impresión diagnóstica: Compromiso parenquimatoso pulmonar bilateral multifocal altamente sugerente de neumopatía COVID 19. Adenopatía mediastínica, inespecífica.